Tomografía computada de tórax

Descripción de hallazgos:
No se observan defectos de llene en el árbol arterial pulmonar compatible con trombos. Tronco de la arteria pulmonar aumentado de diámetro, mide 37 mm. Cámaras cardíacas de tamaño conservado, con relación ventrículo derecho-ventrículo izquierdo menor de uno. Aorta elongada con placas ateromatosas, algunas gruesas, de aspecto complejo. No se observan engrosamientos parietales sospechosos de un compromiso inflamatorio. Placas de ateroma en arterias coronarias. No se observan linfonodos mediastínicos aumentados de tamaño. Superficies pleurales y pericardio sin alteraciones. Árbol traqueo-bronquial principal permeable. No se observan imágenes de condensación, ni nódulos mayores de 4 mm. Bandas atelectásicas subsegmentarias basales bilaterales. Cambios degenerativos en los cuerpos vertebrales dorsales. Alambres de esternotomía continuos.

Impresión:
Examen sin hallazgos sugerentes de un compromiso inflamatorio aórtico Bandas atelectásicas basales bilaterales. Arterosclerosis aórtica y coronaria.